Tomografía computada de tórax

Descripción de hallazgos:
Árbol tráqueo-bronquial principal permeable. No se observa imágenes de condensación ni nódulos. Atelectasias subsegmentarias de predominio basal. Superficies pleurales y pericardio sin alteraciones. Sonda enteral con extremo en esófago distal. Corazón aumentado de tamaño. Grandes vasos mediastínicos de calibre y trayecto normales. No se observa linfonodos mediastínicos aumentados de tamaño. Esqueleto torácico sin lesiones traumáticas ni destructivas evidentes.

Impresión:
Cardiomegalia. Atelectasias basales.